TC DE TÓRAX

HALLAZGOS:
Árbol tráqueo-bronquial principal permeable con tubo traqueal bien situado. Pulmones bien insuflados, sin imágenes de condensación ni nódulos. No se observa derrame pleural, tampoco neumotórax. No se observa linfonodos mediastínicos aumentados de tamaño. Corazón de tamaño normal, sin derrame pericàrdico. Grandes vasos mediastínicos de trayecto y calibre normal. El estudio con algoritmo óseo no muestra rasgos de fractura evidentes.

IMPRESIÓN:
Examen sin hallazgos de significado patológico.